TOMOGRAFÍA COMPUTADA DE TÓRAX
DESCRIPCIÓN DE HALLAZGOS: Árbol tráqueo-bronquial principal permeable. Sin imágenes sugerentes de condensación, derrame pleural ni neumotórax. No se observa nódulos pulmonares. Superficies pleurales sin alteraciones. Cisura accesoria en el lóbulo inferior derecho. Corazón de tamaño normal. Leve cantidad líquido pericárdico. Grandes vasos mediastínicos de trayecto y calibre normales. El tronco de la arteria pulmonar es de calibre normal, mide 26 mm. Dilatación de arterias bronquiales hasta 3,2 mm. No se observa linfonodos mediastínicos aumentados de tamaño. Linfonodo axilar izquierdo de morfología redondeada de 10 mm, inespecífico. Reservorio de quimioterapia subcutáneo, ubicado en la región pectoral derecha, con extremo distal del catéter en vena cava superior. Esqueleto torácico sin lesiones.
IMPRESIÓN: Examen sin hallazgos patológicos, sin evidencia de diseminación torácica.